Informe de TC de tórax
Hallazgos: Árbol tráqueo-bronquial principal de calibre normal y permeable. Pulmones hipo insuflados. Bandas atelectásicas bibasales, asociadas a infiltrado intersticial basal derecho, con imágenes de relleno alveolar y escaso broncograma aereo. Nódulos sólidos de base pleural de 16 mm en el segmento anterior del lóbulo superior izquierdo y de 17 mm en el segmento basal posterior del lóbulo inferior derecho de bordes parcialmente definidos, espiculados y tenue opacidad en vidrio esmerilado en su periferia. Leve derrame pleural bilateral. Aorta toráxica, troncos arteriales supra aorticos y arteria pulmonar de calibre normal. Corazón de tamaño normal, sin derrame pericardico. No se observa linfonodos mediastínicos mayores a 10 mm.
Impresión diagnóstica: Foco de condensación pulmonar basal derecho, asociado a bandas atelectásicas bibasales. Nódulos pulmonares. Leve derrame pleural bilateral.